TC DE TÓRAX
HALLAZGOS: Arbol traqueobronquial principal permeable. No observo focos de condensación. Opacidades parenquimatosas lineales en lóbulo medio, língula y lóbulo superior del derecho, de aspecto cicatricial-atelectásico. No observo signos de enfermedad pulmonar intersticial. En el mediastino no se aprecia adenopatías. Aorta y arteria pulmonar de calibre normal. Pequeña placa de engrosamiento pleural anterior izquierda cercana a los vasos mamarios internos. Pequeños granulomas calcificados en el lóbulo superior derecho.
IMPRESIÓN DIAGNÓSTICA: Examen sin evidencias de enfermedad pulmonar intersticial. Pequeñas atelectasias bilaterales.